TC de tórax

Descripción de hallazgos:
Árbol traqueo-bronquial principal permeable. Tubo endotraqueal con extremo a 45 mm de la carina. Han disminuido en densidad y tamaño las extensas condensaciones bilaterales, persistiendo algunos focos de menor tamaño de predominio basal y apical hacia el aspecto declive. También han disminuido de densidad las opacidades en vidrio esmerilado. Persiste el engrosamiento septal asociado, determinando patrón en “empedrado”. Superficies pleurales y pericardio sin alteraciones. Corazón de tamaño normal. Calcificaciones en vasos coronarios. Grandes vasos mediastínicos de calibre y trayecto conservado. Catéter venoso central periférico derecho con extremo en vena cava superior. No se observa linfonodos mediastínicos ni axilares mayores de 10 mm. Esqueleto torácico sin lesiones infiltrativas. Secuelas consolidadas de fracturas de arcos costales posteriores izquierdos 8º 8al 11º. Sonda enteral con extremo infradiafragmático.

Impresión:
Disminución de densidad y tamaño de las opacidades pulmonares multifocales, persistiendo algunos de los focos de condensación en regiones declives. Ateromatosis coronaria. Secuelas consolidadas de fracturas costales posteriores izquierdas. Resto sin cambios.